Tomografía computada de tórax

Descripción de hallazgos:
Se logra adecuada opacificación de la arteria pulmonar y de ramas principales. Defectos de llene en arteria segmentaria basal posterior del lóbulo inferior derecho y subsegmentaria medial del lóbulo medio, compatible con trombos. El tronco de la arteria pulmonar mide 22 mm. La relación VD/VI mayor a 1. Árbol tráqueo-bronquial principal permeable. Grandes vasos mediastínicos de trayecto y calibre normal. Pequeñas opacidades basales posteriores derechas. No se observan signos de derrame pleural ni neumotórax. No se observa linfonodos mediastínicos aumentados de tamaño. Corazón de tamaño normal.

Impresión diagnóstica:
Tromboembolismo pulmonar de nivel segmentario derecho, según lo descrito, sin signos de sobrecarga del ventrículo derecho.